TC DE TÓRAX
ANTECEDENTES: Infarto agudo del miocardio con SDST inferolateral, enfermedad de tres vasos, hipertensión, tabaquismo.
HALLAZGOS: Vía aérea principal permeable. Engrosamiento difuso de las paredes bronquiales. No se observa focos de condensación. Atelectasias subsegmentarias en los lóbulos inferiores. Enfisema pulmonar leve de predomino paraseptal. No se observa nódulos de aspecto sospechoso. No se observa derrame pleural. Grandes vasos mediastínicos de calibre conservado. Placas de ateroma parcialmente calcificadas aórticas. Corazón de tamaño normal. No se observa derrame pericárdico. Calcificaciones coronarias. No se identifica adenopatías mediastínicas, hiliares ni axilares. Algunos ganglios hiliares calcificados. Esqueleto torácico sin lesiones destructivas.
IMPRESIÓN DIAGNÓSTICA: Enfisema pulmonar. Atelectasias bibasales. Ateromatosis aortocoronaria.